Hallazgos:
Adecuada opacificación de la arteria pulmonar y sus ramas principales. No se observan defectos de llene en el árbol arterial compatibles con tromboembolismo. Tronco de la arteria pulmonar de 33 mm de diámetro. Cámaras cardiacas izquierdas aumentadas de tamaño, relación VD/VI < 1. Pericardio sin alteraciones. Ateromatosis aortocoronaria, sin variación. No identifico linfonodos aumentados de tamaño. Derrame pleural moderado a derecha y leve a izquierda, de similar cuantía. Persiste engrosamiento del intersticio peribroncovascular y periférico de carácter congestivo. Enfisema paraseptal y centrolobulillar, con múltiples quiste enfisematoso bilaterales, sin cambios. Foco relleno alveolar periférico en el lóbulo superior izquierdo, que estaba presente previamente, de leve mayor tamaño. Áreas de retículo subpleural y peribroncovascular difuso con algunas bronquiolectasias por tracción, sin variación. Granulomas calcificados pulmonar en ambos lóbulos superiores. No se han agregado lesiones nodulares pulmonares ni áreas de condensación. Vía aérea permeable. No se han agregado lesiones óseas destructivas.

Impresión:
Estudio negativo para tromboembolismo pulmonar. Cardiomegalia. Persisten signos de edema pulmonar, de menor cuantía que en estudio anterior. Foco de condensación del lóbulo superior izquierdo, posiblemente inflamatorio. Resto sin variación.